Informe de TC de tórax
Descripción de hallazgos: Tráquea y bronquios principales permeables. No se identifica focos de condensación pulmonar. Persisten sin variaciones los nódulos con calcificación central del lóbulo medio (imagen 205) y del lóbulo superior derecho (imagen 93). Estos nódulos son de aspecto no agresivo. No han aparecido nuevas imágenes nodulares. Pleura y pericardio sin alteraciones. Corazón de tamaño normal. Grandes vasos mediastínicos de calibre y trayecto normales. Placas de ateroma parcialmente calcificadas en la raíz de la subclavia izquierda y en la aorta sin cambios. No se observa adenopatías mediastínicas. No se identifica lesiones óseas traumáticas ni destructivas.
Impresión diagnóstica: Examen sin cambios respecto a estudio previo. Dra. [NOMBRE] Dr. [NOMBRE] INFORME SEGÚN PROTOCOLO RECIST 1.1 LESIONES TARGET: No LESIONES NO TARGET: No LESIONES NUEVAS: No.